TC DE TÓRAX
DESCRIPCIÓN DE HALLAZGOS: Árbol tráqueo-bronquial principal permeable. Grandes vasos mediastínicos de trayecto y calibre normal. Pulmones bien insuflados. Áreas de vidrio esmerilado y retículo intralobulillar en ambos pulmones, de predominio periférico y basal, asociado a bronquiectasias y bronquiolectasias, lo que sugiere fibrosis. Nódulos pulmonares de 1 cm y 1,7 cm en su diámetro máximo en el segmento anterior del lóbulo superior izquierdo, el mayor de ellos de contorno irregular y con una calcificación periférica. Escaso enfisema. No se observa derrame pleural. Se observa varios linfonodos mediastínicos aortopulmonares y paratraqueales bilaterales, no mayores de 10 mm en el eje menor Corazón de tamaño normal. Columna dorsal sin hallazgos patológicos
IMPRESIÓN: Nódulo pulmonar del lobulo superior izquierdo, sospechoso de malignidad. Enfermedad pulmonar difusa con elementos de fibrosis